TC de tórax
Antecedentes clínicos: Compromiso de conciencia estudio. Obs. Neo oculto.
Hallazgos: Tubo traqueal bien situado. Secreciones en el bronquio fuente derecho. Atelectasia en los segmentos posteriores de ambos lóbulos inferiores y basal lateral del lóbulo inferior izquierdo. No se observan focos de condensación ni nódulos sospechosos. Superficies pleurales normales, sin derrame. Aorta torácica y arteria pulmonar de calibre conservado. Corazón de tamaño normal. No se observan adenopatías hiliares o mediastínicas. Vía venosa con extremo insinuado en la vena cava superior. Sonda enteral avanzada al abdomen. Linfonodos cervicales inferiores y axilares normales. Estructura ósea sin lesiones.
Impresión diagnóstica: Atelectasias posteriores bilaterales. Examen sin hallazgos sugerentes de enfermedad neoplásica en el tórax.